TC de tórax
Descripción de hallazgos: Vía aérea principal permeable. Respecto a examen previo han disminuido en extensión las opacidades en vidrio esmerilado peribroncovasculares del lóbulo medio y lóbulo superior derecho. Han aparecido algunas opacidades en vidrio esmerilado en el segmento anterior del lóbulo superior izquierdo y en la língula, asociadas a engrosamiento septal de contorno liso y algunos nódulos centrolobulillares en vidrio esmerilado. Leve derrame pleural bilateral mayor a derecha asociado a fenómenos atelectásicos de los lóbulos inferiores, no visibles en examen previo. No se observa neumotórax. Grandes vasos mediastínicos de trayecto conservados. El tronco de la arteria pulmonar mide 33 mm. Corazón de tamaño normal. Moderado derrame pericárdico. Han aumentado significativamente de tamaño los linfonodos axilares, cervicales inferiores, mediastínicos e hiliares bilaterales al comparar con estudio anterior. Catéter venoso yugular izquierdo con extremo en vena cava superior.
Impresión: Adenopatías cervicales inferiores, axilares, mediastínicas, hiliares bilaterales asociado engrosamiento septal focal en el pulmón izquierdo por compromiso linfático, que en el contexto de la paciente es compatible con síndrome linfoproliferativo agudo. Leve derrame pleural bilateral mayor a derecha y moderado derrame pericárdico.